Hallazgos:
Control linfoma no Hodgkin, craniectomía descompresiva. Se compara con scanner de diciembre de 2019. Hallazgos. Tráquea permeable. Traqueostomía, bien situada, algunas secreciones traqueales y en bronquio fuente izquierdo. Oclusión por secreciones del bronquio para el lóbulo inferior derecho. Atelectasia de gran parte de los lóbulos inferiores. No se observa condensaciones. Respecto a estudio previo hay significativa reexpansión del lóbulo medio. Leve enfisema pulmonar paraseptal y trazas de enfisema centrolobulillar. Vasos del mediastino permeables y de calibre normal. Placas de ateroma calcificadas parietales aórticas y en troncos supraaórticos. Catéter central periférico izquierdo con extremo distal en vena cava superior. Corazón de tamaño normal. Calcificaciones en los velos de la válvula aórtica. No se observa derrame pericárdico. Calcificaciones coronarias. No se identificaron adenopatías. Derrame pleural laminar izquierdo. Atrofia de musculatura de la cintura escapular. No se observan lesiones óseas de carácter agresivo. Alteración de la densidad ósea en las cabezas humerales.

Impresión:
Atelectasia de lóbulos inferiores, con oclusión por secreciones del bronquio lobar inferior derecho. Leve enfisema pulmonar. Ateromatosis aortocoronaria. Derrame pleural laminar izquierdo.